Informe de TC de tórax
Hallazgos: Árbol tráqueo bronquial principal permeable. No se observan focos de condensación. Leve enfisema centrolobulillar y paraseptal de predominio en lóbulos superiores. En el segmento ápico posterior del lóbulo superior izquierdo se identifican cuatro imágenes de densidad cálcica la mayor de ellas de 14 x 10 mm, lo que se asocia a algunas bandas de aspecto cicatricial hacia el ápex. No se observan nódulos sospechosos. Superficies pleurales y pericardio sin alteraciones. Corazón de tamaño. Tronco de la arteria pulmonar de calibre normal. Ateromatosis de la aorta abdominal. Grandes vasos mediastínicos de calibre y trayecto normales. No se observan linfonodos mediastínicos aumentados de tamaño. No se identifica lesiones óseas traumáticas ni destructivas.
Impresión: Enfisema centrolobulillar y paraseptal. Granulomas calcificados en el lóbulo superior izquierdo.